Tomografía computada de tórax
Descripción de hallazgos: Lesión tumoral conocida en la unión gastroesofágica que impresiona de menor tamaño respecto a examen previo, dificilmente comparable de manera objetiva dado el desplazamiento completo de la prótesis esofágica, la cual se ubica en toda su extensión a nivel del cuerpo y fondo gástrico. En estas condiciones el tamaño de dicha lesion se estimó en 24 mm. Árbol traqueo-bronquial principal permeable. Persiste patrón reticular intralobulillar subpleural. Nódulo en segmento inferior de lingula ha disminuido de tamaño actualmente mide 6.6 mm. Nódulo en segmento medial de LM ha disminuido de tamaño, actualmente mide 3 mm. Nódulo en segmento apical del LSD sin cambios respecto a examen previo, mide 3.5 mm. Superficies pleurales y pericardio sin alteraciones. Corazón de tamaño normal. Grandes vasos mediastínicos de trayecto y calibre normales. El tronco de la arteria pulmonar mide 23 mm, la raíz de la Aorta mide 38 mm. Ateromatosis calcificada del cayado aórtico y arterias coronarias. Calcificacion del anillo de válvula mitral. Ganglio de 8 mm subaortico ( en el grupo V), de aspecto inespecífico. No se observan lesiones óseas destructivas.
Impresión diagnóstica: Desplazamiento completo de la prótesis esofágica al estomago. Lesión de aspecto neoplásica de la unión gastroesofágica, de menor tamaño. Nódulos pulmonares Ateromatosis aórtica y coronaria.